Informe de TC de tórax
Antecedentes: Neoplasia de colon. Control. Se compara con tomografía de marzo de 1018.
Descripción de hallazgos: Tráquea y bronquios permeables. Persiste un nódulo de 6 mm el lóbulo inferior izquierdo sin cambios (imagen 189). También persiste una opacidad en vidrio esmerilado en el lóbulo medio, sin variaciones (imagen 157). No se han agregado otras imágenes nodulares ni focos de condensación. Superficies pleurales sin engrosamientos o derrame. Vía venosa en vena cava superior. Corazón y grandes vasos sin cambios. No se observan adenopatías hiliares o mediastínicas. Linfonodos cervicales inferiores y axilares normales. Estructura ósea sin lesiones destructivas o infiltrativas.
Impresión diagnóstica: Pequeños nódulos pulmonares sin cambios.